Informe de TC de tórax

Descripción de hallazgos:
Neumotórax derecho de leve cuantía. El espacio pleural derecho se ve ocupado por varias burbujas de gas en ubicación no dependiente, material hiperdenso de pleurodesis, y moderada cantidad de líquido, que determina atelectasia pasiva de los segmentos basales del lóbulo inferior derecho. Foco de relleno alveolar del segmento posterior del lóbulo superior derecho. Campo pulmonar izquierdo bien expandidos, sin áreas de condensación. El árbol tráqueo-bronquial principal permeable. En el mediastino se advierte adenopatías de ubicación paratraqueal inferior y subcarinal de hasta 10 mm de diámetro. La aorta y la arteria pulmonar de calibre normal. Corazón de tamaño normal. No observo derrame pericárdico. Moderado enfisema en las partes blandas de la pared torácica derecha.

Impresión:
Mínimo neumotórax derecho. Contenido hidroaéreo organizado en la cavidad pleural derecha. Atelectasia pasiva del lóbulo inferior derecho. Pequeño foco de condensación del lóbulo superior derecho. Adenopatías mediastínicas. Enfisema paraseptal.